Informe de TC de tórax
Descripción de hallazgos: Árbol tráqueo - bronquial principal permeable. Engrosamiento difuso de las paredes bronquiales. No se identifica focos de condensación. Leve enfisema paraseptal. Elementos intersticiales con patrón reticular de distribución periférica y discreto predominio en las bases, asociado a la presencia de algunas bronquiectasias y bronquiolectasias por tracción. No se identifica áreas de panalización. Opacidad nodular focal de 9 mm en el segmento anterior del lóbulo superior derecho (imagen 40). Otros pequeños nódulos menores de 5 mm bilaterales. No se observa derrame pleural. Pericardio sin alteraciones. Corazón de tamaño normal. Ateromatosis coronaria. Calcificaciones en los planos valvulares aórtico y mitral. Grandes vasos mediastínicos de calibre y trayecto normales. Calcificaciones parietales aórticas y de troncos supraaórticos. Linfoadenopatías mediastínicas paratraqueales superiores e inferiores derechas y paratraqueales inferior izquierda hasta 20 mm en el eje menor. Linfonodos retropectorales izquierdos de hasta 8 mm. No se visualiza el lóbulo tiroideo izquierdo, el lóbulo tiroideo derecho presenta un nódulo hipodenso de 9 mm. Esqueleto torácico sin lesiones traumáticas ni infiltrativas evidentes.
Impresión: Adenopatías mediastínicas y retropectorales izquierdas. Signos de enfermedad pulmonar intersticial difusa con patrón de posible UIP. Leve enfisema pulmonar. Opacidad pulmonar focal del lóbulo superior derecho de naturaleza indeterminada. Ateromatosis aórtica, coronaria y de troncos supraaórticos.